Tomografía computada de tórax

Hallazgos:
Árbol tráqueo-bronquial principal permeable. Opacidades en vidrio esmerilado bilaterales, parcheadas , de predominio periférico, asociado a focos de condensación en ambos lóbulos inferiores y língula, y bandas parenquimatosas subpleurales bibasales. No se observan nódulos sospechosos. Superficies pleurales y pericardio sin alteraciones .No se observa derrame pleural. Corazón de tamaño normal. Grandes vasos mediastínicos de trayecto y calibre normal. Leve ateromatosis del arco aórtico. Adenopatía subcarinal de 10 mm. Hemangioma del cuerpo vertebral T4. Hígado de forma, tamaño normales, con disminución difusa de su densidad.

Impresión:
Hallazgos altamente sugerentes de neumonía multifocal por COVID-19. Hemangioma del cuerpo vertebral T4. Esteatosis hepática difusa.